TC de tórax
Hallazgos: Árbol traqueo-bronquial principal permeable, con calcificaciones en su pared. Se identifican focos de ocupación del espacio aéreo con distorsión de la arquitectura, bronquiectasias y bronquiolectasias por tracción de predominio en lóbulos superiores, asociado a opacidades lineales y numerosos pequeños nódulos, algunos con distribución perilinfática (septal y en las cisuras). Además se identifica un foco de vidrio esmerilado en relación al segmento lateral del lóbulo medio. Nódulo pulmonar en el segmento anterior del lóbulo superior derecho, mide 20 mm de diámetro mayor Pericardio sin alteraciones. Corazón de tamaño normal. Grandes vasos mediastínicos de trayecto y calibre normales. Ateromatosis aortocoronaria y de troncos supraaórticos calcificada, algunas placas en el origen del tronco celíaco y arteria renal izquierda. Múltiples adenopatías traqueales superiores e inferiores, subcarinales y periaórticas, de hasta 13 mm. Adenopatías hiliares, más evidentes en el lado izquierdo. Fractura por aplastamiento de T7, signos de espondilosis dorsal y nódulo de schmorl en el cuerpo vertebral de T12.
Impresión diagnóstica: Signos de fibrosis pulmonar, engrosamiento intersticial y adenopatías sospechosa de una sarcoidosis en etapa avanzada. Considerar dentro del diagnóstico diferencial una fibroelastosis pleuropulmonar. Se sugiere estudio histológico. Opacidad focal en vidrio esmerilado en el lóbulo medio que puede estar en el mismo contexto o corresponder a un foco inflamatorio - infeccioso sobreagregado.